Informe de TC de tórax
Antecedentes clínicos: Obs. Tromboembolismo pulmonar.
Descripción de hallazgos: Artefactos de movimiento que limitan la evaluación. En éstas condiciones no se observan trombos hasta nivel lobar. La arterias segmentarias y subsegmentaria no son evaluable. Tronco de la arteria pulmonar de calibre conservado. Corazón de tamaño normal con engrosamiento de la pared VI. Calcificaciones gruesas en el anillo la válvula mitral y calcificaciones en la válvula aórtica. Cambios de ateromatosos de la pared aórtica. No se observan adenopatías mediastínicas o hiliares. Dilatación esofágica con contenido en su interior líquido y aire. Probable hernia hiatal por deslizamiento. Tráquea y bronquios permeables. Opacidad de aspecto atelectásico en la base derecha. Hernia de Bochdalek con contenido adiposo. No se observan lesiones óseas.
Impresión diagnóstica: Examen limitado. No se observan trombos en arterias centrales pulmonares. Dilatación del esófago. Atelectasias basales derechas.